TOMOGRAFÍA COMPUTADA DE TÓRAX

DESCRIPCIÓN DE HALLAZGOS:
Corazón y vasos del mediastino de calibre y trayecto normales. No observo adenopatías mediastínicas, algunas calcificaciones aórticas y coronarias. Traquea y grandes bronquios de calibre y trayecto normales. No observo focos de condensación en el parénquima pulmonar. A nivel de la cisura a izquierda se observa un nódulo ovalado de 5 mm, probablemente un linfonodo. No observo lesiones óseas destructivas. Calcificaciones del arco aórtico y las arterias coronarias.

IMPRESIÓN:
Nódulo cisural del campo pulmonar izquierdo, con aspecto de linfonodo. Como medida de seguridad eventualmente controlar. Ateromatosis coronaria.